Informe de TC de tórax

Hallazgos:
Árbol traqueo-bronquial principal permeable. Pulmones adecuadamente insuflados, sin imágenes de condensación. Nódulos pulmonares de 3 mm en el segmento anterior y posterior del lóbulo superior derecho (imagen 103 y 99 respectivamente). Bandas atelectasias en los lóbulos inferiores, mayor a izquierda. No se identifica derrame pleural. Corazón de tamaño normal. Pericardio sin alteraciones. Grandes vasos mediastínicos de trayecto y calibre normales. Adenopatías paracardiacas de hasta de 11 mm a derecha, mamaria interna izquierda de 12 mm y periesofágicas derechas de hasta 9 mm. Esqueleto torácico sin lesiones traumáticas ni infiltrativas evidentes.

Impresión:
Pequeños nódulos pulmonares derechos, de naturaleza indeterminada. Adenopatías mediastínicas.